DESCRIPCIÓN DE HALLAZGOS: Árbol traqueo-bronquial principal permeable. No se observa focos de condensación. El nódulo del segmento basal lateral del lóbulo inferior derecho (imagen 211) no presenta variaciones en comparación con el estudio previo. No han aparecido nuevos nódulos. Superficies pleurales y pericardio sin alteraciones. Corazón de tamaño normal. Grandes vasos mediastínicos de calibre y trayecto normales. No se observa linfonodos mediastínicos aumentados de tamaño. Esqueleto torácico sin lesiones traumáticas ni infiltrativas evidentes. Reservorio de quimioterapia sobre músculo pectoral mayor derecho, y su catéter con extremo distal en la vena cava superior, sin cambios de posición.
IMPRESIÓN: Control nódulo pulmonar derecho, sin variaciones en comparación con el estudio previo.